Hallazgos: Árbol traqueo bronquial principal permeable. Parénquima pulmonar sin imágenes de condensación. Pequeño nódulo calcificado de 3 mm en el segmento ápico - posterior del lóbulo superior izquierdo, benigno. No se observan linfonodos mediastínicos aumentados de tamaño. Corazón aumentado de tamaño. Pericardio sin alteraciones. Grandes vasos mediastínicos de trayecto y calibre normales. Calcificación aortica leve. No se observa derrame pleural. Cambios degenerativos de columna dorsal.
Impresión: Cardiomegalia.